HALLAZGOS:
Examen técnicamente adecuado, con buena opacificación de la arteria pulmonar y sus ramas. Múltiples defectos de llene centrales compatibles con trombos de aspecto reciente, cuyo compromiso es evidente a partir de la arteria pulmonar derecha, extendiéndose a las ramas para los tres lóbulos, comprometiendo casi la totalidad de los segmentos. A izquierda se identifica compromiso en las ramas lingular y también en los segmentos basales posterior y medial. Tronco de la arteria pulmonar de 29 mm de diámetro. Cámaras cardiacas de tamaño conservado, con relación VD/VI < 1. No se observa derrame pericárdico. Grandes vasos mediastínicos de trayecto conservado. Leve ateromatosis calcificada aórtica. Algunos linfonodos mediastínicos menores a 10 mm. Tráquea y bronquios principales permeables. El aspecto posterior de la tráquea se observan cóncavo en su aspecto posterior. Tenues opacidades en vidrio esmerilado de predominio en las regiones posteriores, de aspecto hipoventilatorio. Leve enfisema paraseptal bilateral. Finas bandas atelectásicas subsegmentarias basales izquierdas. No se observa focos de condensación, derrame pleural ni neumotórax. Tampoco se observan nódulos pulmonares sospechosos. Nódulo tiroideo derecho hipodenso de 5 mm. Leves cambios degenerativos de la columna dorsal.

IMPRESIÓN:
Extenso tromboembolismo pulmonar multisegmentario bilateral de aspecto reciente, sin signos de sobrecarga de cavidades derechas ni hipertension pulmonar. Leve enfisema pulmonar bilateral. Finas bandas atelectásicas subsegmentarias basales izquierdas. Nódulo tiroideo derecho.